Antecedentes: Neoplasia renal. Se compara con tomografía de mayo de 2018.
Descripción de hallazgos: Tráquea y bronquios permeables. Parénquima pulmonar sin focos de condensación. El nódulo de la língula, mide 13 mm y medía 19 mm en el examen anterior. El nódulo del lóbulo inferior derecho adyacente a la cisura mayor, medía 9 mm y mide 7 mm en este control. Un nódulo del lóbulo superior izquierdo ya no es visible. Ha disminuido de tamaño una opacidad nodular adyacente a la superficie mediastínica basal izquierda. No se observa derrame pleural. Aorta torácica y arteria pulmonar de calibre conservado. Corazón de tamaño normal. Adenopatía paratraqueal derecha de menor tamaño, en el estudio anterior medía 34 mm y mide 30 mm en el eje menor. Linfonodo hiliar derecho de 8 mm, sin cambios. La adenopatía retrocrural se observa mal definida y de menor tamaño en este control. Estructura ósea sin lesiones destructivas o infiltrativas.
Impresión diagnóstica: Disminución de tamaño de los nódulos pulmonares y adenopatía paratraqueal derecha. Disminución de tamaño de la adenopatía retrocrural.